Informe de TC de tórax

Hallazgos:
Árbol traqueo-bronquial principal permeable. Pulmones sin imágenes de condensación. Opacidades reticulares distribuidas preferentemente en los segmentos basales pulmonares asociadas a bronquiolectasias por tracción, de similar extensión que en estudio previo. No se observa panalización. Nódulos pulmonares bilaterales, la mayoría de ellos ha disminuido levemente de tamaño respecto a estudio previo y algunos no presentan variaciones. A derecha el de mayor tamaño mide 8 mm (imagen 78) y previamente medía 8.8 mm y a izquierda, el de mayor tamaño mide actualmente 6.5 mm en el LSI (imagen 64) versus 7.6 mm en el estudio previo. No se observa nuevos nódulos pulmonares. Dos quistes del espacio aéreo en el LID sin cambios. Superficies pleurales normales, sin derrame. Placas de ateroma calcificadas en la pared aórtica, troncos supraaórticos y en arterias coronarias. Leve dilatación de 2,51 mm de las arterias bronquiales. Corazón de tamaño normal. Electrodos de marcapasos con extremos distales en aurícula y ventrículo derecho. No se observan linfonodos mediastínicos aumentados de tamaño. Esqueleto torácico sin lesiones traumáticas ni infiltrativas evidentes. Marcapasos en tejido subcutáneo de región pectoral izquierda, con electrodos en aurícula y ventrículo derechos. Reservorio subcutáneo pectoral derecho con catéter con extremo distal en vena cava superior. Nódulo hipodenso tiroideo izquierdo.

Impresión:
Nódulos pulmonares bilaterales, algunos de discreto menor tamaño y el resto estable respecto a examen previo. Enfermedad pulmonar intersticial con algunos elementos de fibrosis, estable. Ateromatosis aórtica y coronaria.